TC DE TÓRAX
HALLAZGOS: Árbol tráqueo-bronquial principal permeable, con calcificaciones parietales. Pulmón izquierdo, sin focos de condensación ni derrame pleural. Extenso derrame pleural derecho loculado, con mayor realce de la pleura tras la administración del medio de contraste. Foco de condensación atelectásica basal derecho. Arteria pulmonar de calibre en límite superior a nivel de su tronco principal, mide 30mm. Linfonodo mediastínico para aórtico de hasta 12mm. Corazón aumentado de tamaño, sin signos de derrame pericardico. Aorta levemente elongada. Ateromatosis calcica aórtica y coronaria. Esófago aumentado de calibre con contenido hidro aereo. Imágenes hipodensas hepáticas y renales bilaterales. Nódulo sólido suprarrenal izquierdo, de 13mm. Dilatación de la vía biliar intra y extrahepática. Nódulo tiroídeo derecho heterogéneo con algunas calcificaciones en su interior, mide 3cm. de diámetro mayor.
IMPRESIÓN: Foco de condensación atelectásica basal derecho, asociado a extenso derrame pleural loculado, de aspecto inflamatorio. Quistes hepáticos. Dilatación de vía biliar. Nódulo tiroídeo derecho.